TOMOGRAFÍA COMPUTADA DE TÓRAX
HALLAZGOS: Artefcto de movimiento respiratorio, que degrada la calidad de la imagen. Vía aérea principal permeable. No se observa focos de condensación. Fenómenos atelectásicos bibasales. Signos de enfermedad intersticial pulmonar bilateral, con elementos de fibrosis, sin variaciones significativas. Derrame pleural leve a derecha y laminar a izquierda. Grandes vasos mediastínicos de calibre y trayecto conservados. Corazón de tamaño normal. Leve cantidad de líquido pericárdico. Linfonodos cervicales inferiores, supraclaviculares, axilares bilaterales, mediastínicos prevasculares, subaórticos, paratraqueales inferiores bilaterales y subcarinales aumentados de tamaño hasta 17 mm en su diámetro menor en la región supraclavicular derecha, de mayor tamaño que en examen previo.
IMPRESIÓN DIAGNÓSTICA: Derrame pleural derecho leve y laminar izquierdo. Adenopatías supraclaviculares, axilares y mediastínicas bilaterales, de mayor tamaño que en examen previo. Resto del examen sin variaciones significativas.